Informe de TC de tórax

Hallazgos:
Árbol traqueo-bronquial principal permeable, de paredes levemente engrosadas. Opacidades pleuropulmonares bilaterales en lóbulos superiores (predominio biapical) y língula. Se asocian a leve distorsión de la arquitectura pulmonar y signos de fibrosis (bronquiolectasias por tracción). No presentan cambios. Nódulo sólido de 4 mm en el segmento apicoposterior del LSI (im 29), sin cambios. Se observa también otros nódulos sólidos menores de 4 mm (im 35, im 89) y algunos calcificados a derecha. Patrón de atenuación en mosaico difuso bilateral. Corazón de tamaño normal. Calcificaciones coronarias. Aorta y arteria pulmonar de calibre normal. Placas parietales aorticas, algunas calcificadas. No se observa adenopatías mediastínicas. Esqueleto torácico sin lesiones traumáticas ni infiltrativas evidentes. Lecho vesicular parcialmente visualizado con imagen cálcica en su interior. Dilatación de la vía biliar extrahepática.

Impresión:
Hallazgos compatibles con fibroelastosis pulmonar. No se observa progresión con respecto a examen previo. Patrón en mosaico sugerentes de enfermedad de la via aérea pequeña. Nódulos pulmonares, de naturaleza indeterminada. Ateromatosis aorto-coronaria. Imagen cálcica en lecho vesicular y dilatación de la vía biliar. Se sugiere estudio dirigido.